INFORME DE TC DE TÓRAX
HALLAZGOS: Árbol tráqueo-bronquial principal permeable. Pulmones bien insuflados, sin sombras de condensación. En segmento basal posterior del lóbulo inferior derecho se evidencia un nódulo de 6mm. Fenómenos hipoventilatorios posteriores, algo mayor a izquierda. No se observa derrame pleural. No se observa linfonodos mediastínicos aumentados de tamaño. Grandes vasos mediastínicos de trayecto y calibre normal. Se evidencian algunas finas placas de ateroma calcificadas en aorta y arterias coronarias. Corazón de tamaño normal. Fracturas transversas de arcos costales posteriores derechos de 10ma y 11ra costillas y arco anterior de 9na.
IMPRESIÓN DIAGNÓSTICA: Fracturas costales derechas sin signnos de complicación intratoracica. Nódulo pulmonar derecho de naturaleza no determinada. Ateromatosis cálcica aórtica y coronaria.